Informe de TC de tórax
Hallazgos: Tráquea y bronquios principales permeables, moderada cantidad de secreciones adosadas a la pared de la tráquea. Pulmones parcialmente insuflados, con opacidades de relleno alveolar y reticulares gruesas en relación a los segmentos basales de ambos lóbulos inferiores y segmento inferior de la língula, existe bronquiectasias especialmente hacia la língula. No observo imagen de masa pulmonar. Ganglios calcificados en la región subcarinal del mediastino. Aorta y arteria pulmonar de calibre normales, corazón de tamaño conservado. Aorta torácica marcadamente elongada y tortuosa. Adenopatía mediastínica prevascular de 10 mm, inespecífica. No observo lesiones óseas destructivas. No hay derrame pleural ni pericárdico, extensas placas pleurales calcificadas a derecha.
Impresión diagnóstica: Opacidades de relleno alveolar basales, plantean fenómenos de aspiración. Ateromatosis cálcica aórtica. Placa pleural calcificada a derecha, y ganglios calcificados hiliares y mediastínicos, pueden ser secuela de derrame pleural tuberculoso. Adenopatía mediastínica inespecífica.